HALLAZGOS: El pequeño nódulo pulmonar de 3 mm en el segmento anterior del lóbulo superior derecho y el nódulo subpleural mm del lobulo medio derecho no presentan variaciones No han aparecido otros nódulos. No se observan focos de condensación ni signos de enfermedad intersticial. Grandes vasos de configuración y calibre conservado. Remanente de tejido tímico en mediastino anterior, sin cambios de tamaño. No se observan linfonodos mediastínicos. Linfonodos axilares normales.
IMPRESIÓN: Nódulos pulmonares derechos sin cambios al comparar con estudio previo.